Informe de TC de tórax

Descripción de hallazgos:
Árbol tráqueo-bronquial principal permeable. Engrosamiento de paredes bronquiales. Se observa áreas con atenuación en vidrio esmerilado asociado a nódulo centrolobulillares con morfología en árbol en brote, de predominio en segmento posterior del LSD. Otras opacidades nodulares bilaterales con atenuación en vidrio esmerilado. Opacidades irregulares de aspecto residual en ambos ápices. No se observan imágenes de condensación. No se observa derrame pleural. Grandes vasos mediastínicos de trayecto y calibre normal. Ateromatosis aórtica y de troncos supraaórticos. Linfonodos mediastínicos aumentados de tamaño en ubicación paratraqueal inferior. Corazón de tamaño normal. Incidentalmente se observa colelitisis y esteatosis hepática.

Impresión:
Los hallazgos descritos en parénquima pulmonar son compatibles con bronquiolitis infecciosa. Linfonodos mediastínicos aumentados de tamaño Ateromatosis aórtica y de troncos supraaórticos. Incidentalmente colelitisis y esteatosis hepática